Informe de TC de tórax
Antecedentes: Cardiopatía coronaria, enfermedad de tres vasos. Estudio preoperatorio.
Hallazgos: Vía aérea principal permeables. No se observan condensaciones pulmonares ni nódulos pulmonares sospechosos. Superficies pleurales sin alteraciones y pericardio fino. Corazón de tamaño normal. Grandes vasos mediastínicos de trayecto y calibre normal. Tronco arteria pulmonar de 25 mm de diámetro. Extensa ateromatosis calcificada de arterias coronarias y leve en el arco aórtico. No se observa placas calcificadas en la aorta ascendente tubular. No se observa linfonodos mediastínicos aumentados de tamaño. Espondilosis dorsal. No se observa lesiones óseas traumáticas ni destructivas en esqueleto torácico. La distancia mínima del pericardio al esternón es de 4 mm, medido a nivel del apófisis xifoides.
Impresión diagnóstica: Ateromatosis calcificada aorto-coronaria.